Hallazgos: Árbol tráqueo-bronquial principal permeable. Grandes vasos mediastínicos de trayecto y calibre normal. Pulmones bien insuflados, sin imágenes de condensación ni nódulos. No se observa derrame pleural. Pequeño engrosamiento nodular pleural izquierdo inespecífico. No se observa linfonodos mediastínicos aumentados de tamaño. Corazón de tamaño normal.
Impresión diagnóstica: No se observan nódulos pulmonares. Pequeño engrosamiento pleural izquierdo inespecífico.